TC DE TÓRAX

DESCRIPCIÓN DE HALLAZGOS:
Árbol traqueo-bronquial permeable y de calibre normal. Pulmones bien insuflados Opacidad en el lóbulo superior derecho asociada a signos de disminución de volumen, bronquiectasias y nódulos calcificados, de aspecto cicatricial. Nódulos calcificados en lóbulo superior izquierdo y en el segmento superior del lóbulo inferior derecho. En el lóbulo superior izquierdo, principalmente en lingula se observan algunas opacidades centrolobulillares, áreas en árbol en brote y bronquiectasias asociados a opacidades en vidrio esmerilado basales izquierdas. No se observa neumotórax ni derrame pleural. Grandes vasos de trayecto y calibre normal. Placas de ateroma calcificadas aorticas. Múltiples adenopatías calcificadas mediastínicas.

IMPRESIÓN:
Los hallazgos descritos son compatibles con secuela pulmonar por TBC El aspecto de árbol en brote y la opacidad en vidrio esmerilado en la lingula y en el LII son sugerentes de proceso inflamatorio-infeccioso activo.